HALLAZGOS:
El nódulo espiculado ubicado en el lóbulo superior izquierdo ha disminuido significativamente de tamaño, presentando actualmente un diámetro de 6 mm. Tras la inyección de medio de contraste no se demuestra realce significativo de este nódulo descrito. También han disminuido significativamente la consolidación del lóbulo inferior izquierdo, donde se han hecho evidentes pequeños focos de cavitación en las áreas hipodensas (necróticas). No se han agregado nuevas opacidades pulmonares. En el mediastino han disminuido levemente de tamaño los linfonodos paratraqueales inferiores y subcarinales. Aorta torácica con moderada calcificación parietal. Corazón de tamaño normal. Mínimo enfisema pulmonar.

IMPRESIÓN:
Control de nódulo pulmonar del lóbulo superior izquierdo que ha disminuido significativamente su tamaño, en aproximadamente un 50% lo que sugiere que corresponde a un foco inflamatorio infeccioso, como medida de seguridad se podría controlar con tomografía no contrastada en 6 meses. Significativa disminución de la condensación del lóbulo inferior izquierdo, se han hecho evidentes pequeñas cavitaciones que en el estudio previo correspondían a áreas de necrosis en su espesor. Se ha resuelto el derrame pleural izquierdo.